Informe de TC de tórax
Hallazgos: Dilatación difusa de la tráquea y los bronquios fuentes, con presencia de grandes divertículos con contenido aéreo en el aspecto posterior de la tráquea y del bronquio fuente izquierdo, de hasta 28 mm. La tráquea superior tiene un diámetro máximo anteroposterior de 44 mm, a nivel del cuff del tubo traqueal, cuyo extremo distal se ubica a 50 mm de la carina. Bronquiectasias cilíndricas y varicosas en todos los lóbulos pulmonares. . Nódulos centrolobulillares bilaterales en los segmentos posteriores de los lóbulos superiores, lóbulo medio, língula y lóbulos inferiores, la mayoría con distribución en "árbol en brote", asociados a pequeños focos de relleno alveolar periféricos en los lóbulos superiores y condensaciones segmentarias en los lóbulos inferiores, mayores en el LII, con abundantes tapones mucosos. Leve enfisema pulmonar paraseptal. No se observa derrame pleural ni neumotórax, tampoco neumomediastino. Grandes vasos mediastínicos de calibre conservado. Calcificaciones parietales aórticas. Corazón de tamaño normal. Leve cantidad de líquido pericárdico. Adenopatías subcarinales y paratraqueales inferiores derechas de hasta 18 mm. Sonda enteral avanzada a abdomen. No se observa lesiones óseas destructivas. Secuelas de fracturas costales anteriores izquierdas. Catéter yugular izquierdo con extremo distal insinuado vena cava superior. Múltiples cálculos calcificados en el lumen vesicular.
Impresión: Neumonía multifocal de predominio basal y signos de bronquiolitis infecciosa bilateral. Enfermedad de la vía aérea, con gran dilatación de la vía aérea principal asociada a presencia de divertículos, que puede estar en contexto de traqueobroncomegalia (síndrome de Mounier Kühn) y bronquiectasias bilaterales. Adenopatías mediastínicas. Ateromatosis aórtica. Colelitiasis.